INFORME DE TC DE TÓRAX
HALLAZGOS: Árbol tráqueo-bronquial principal permeable. No se observan focos de condensación. Los nódulos pulmonares descritos en examen previo han aumentado de tamaño, el mayor de los tres en el segmento anterior del lóbulo superior derecho medía 5 mm y actualmente mide7 mm (imagen 60). Han aparecido otros nódulos sólidos de distribución al azar en ambos hemicampos pulmonares el mayor de ellos a derecha del segmento basal posterior del lóbulo inferior derecho, mide 6,6 mm (imagen 115), y a izquierda el de mayor tamaño es de 5,5 mm y se encuentra en segmento basal posterior del lóbulo inferior izquierdo (imagen 84). Corazón de tamaño normal. No se observa engrosamiento ni derrame pericárdico. No se observa engrosamiento ni derrame pleural. Grandes vasos mediastínicos de calibre y trayecto conservado. No se observan linfonodos mediastínicos ni hiliares aumentados de tamaño. Adenopatía paracardiaca de 8 mm. Adenopatías en la pared torácica derecha adyacente a la superficie pleural en la región inferior, en la cadena mamaria izquierda y cervical inferior derecha. Catéter de reservorio pectoral derecho con su extremo distal en vena cava superior. No se observan lesiones óseas de aspecto destructivo. Rasgo de fractura antigua del tercer arco distal izquierdo sin cambios.
IMPRESIÓN DIAGNÓSTICA: Crecimiento y aparición de múltiples nódulos pulmonares bilaterales de aspecto secundario. Adenopatía paracardíaca , parietales y cervical inferior derecha. Resto del examen sin cambios significativos.